INFORME DE TC DE TÓRAX
HALLAZGOS: Árbol traqueobronquial principal permeable. No se observan imágenes de condensación. Banda atelectásica basal izquierda. No se observa derrame pleural ni neumotórax. Grandes vasos mediastínicos de calibre y trayecto habitual. Corazón de tamaño normal. Linfonodos mediastínicos de tamaño normal.
IMPRESIÓN: Examen sin hallazgos patológicos.